HALLAZGOS: Árbol traqueo-bronquial principal permeable. Engrosamiento de las paredes bronquiales bilateral. Bronquiectasias cilíndricas y quísticas a nivel del lóbulo medio. Patrón reticular bibasal de predominio subpleural, con algunas imágenes cistoideas periféricas y bronquiolectasias por tracción. No se observa panalización como rasgo predominante. Nódulos centrolobulillares mal definidos, algunos dispuestos en árbol en brote en lóbulo medio y, en mayor medida, en lóbulos inferiores. Pequeño foco de condensación periférico en el lóbulo medio. Atelectasia parcial de dicho lóbulo. Nódulos de 7 mm en el segmento superior del LID (imagen 57) y de 5 mm en segmento basal lateral del lóbulo inferior izquierdo (imagen 112). Otros pequeños nódulos menores de 4 mm en el LID. Superficies pleurales y pericardio sin alteraciones. Corazón de tamaño normal. Grandes vasos mediastínicos de trayecto y calibre normales. Ateromatosis calcificado del cayado aórtico, vasos supraaórticos y arterias coronarias. Linfonodo paracardiaco izquierdo de 8 mm. Fractura consolidada del cuerpo esternal. Nódulo suprarrenal izquierdo de 15 mm con densidad de -8 UH. Imagen focal hepática hipodensa de 10 mm en el segmento VIII, de aspecto quístico.
IMPRESIÓN: Enfermedad de la vía aérea, con bronquiectasias del lóbulo medio y signos de bronquiolitis bilateral. Pequeño foco de condensación del lóbulo medio. Enfermedad pulmonar difusa con elementos de fibrosis con patrón de posible UIP. Nódulos pulmonares bilaterales de aspecto indeterminado. Nódulo suprarrenal izquierdo con caracteres de adenoma. Ateromatosis aórtica y coronaria.